Tomografía computada de tórax
Hallazgos: Arbol traqueobronquial principal permeable. No se observan imágenes de condensación. Pequeños nódulos pulmonares de 2 mm en segmento basal lateral del lóbulo inferior derecho y el segmento anterior del lóbulo superior derecho, ya descritos en examen previo. No se observa derrame pleural ni neumotórax. La aorta ascendente mide 31 mm. El tronco de la arteria pulmonar mide 24 mm. Placas de ateroma hipodensas en arco aórtico. Ateromatosis cálcica de arterias coronarias. Linfonodos mediastínicos de tamaño normal, algunos de ellos calcificados. Corazón de tamaño normal. No se observa derrame pericárdico.
Impresión: Pequeños nódulos pulmonares de carácter inespecífico, sin cambios significativos con respecto a examen previo.